TC de tórax
Descripción de hallazgos: Tráquea y bronquios permeables, de calibre normal. Parénquima pulmonar de estructura conservada, sin focos de condensación ni nódulos mayores de 3 mm. No se observa derrame pleural. Grandes vasos del mediastino de trayecto y calibre conservado. Imagen de partes blandas que rodea el nacimiento y el origen de la arteria subclavia izquierda de hasta 4 mm. de grosor, sin evidencias de estenosis. El resto de los troncos supraaórticos y la pared aórtica se observan de grosor conservado. Circulación pulmonar normal. Corazón de tamaño normal. Pericardio sin alteraciones. Linfonodos hiliares y mediastínicos de tamaño normal. No se observan adenopatías supraclaviculares o axilares. No se observan lesiones óseas destructivas.
Impresión diagnóstica: Examen sin hallazgos sugerentes de diseminación secundaria en el tórax. Imagen de partes blandas periarterial que rodea parcialmente a la arteria subclavia izquierda en su región proximal, de posible origen inflamatorio. Se sugiere controlar.